TC de tórax
Hallazgos: Árbol tráqueo-bronquial principal permeable. Nodulo perivascular de app 6 mm en LII, no evidente en estudio previo. Menor extensión de las opacidades en vidrio esmerilado del segmento basal posterior del lóbulo inferior derecho y menor engrosamiento de la pared de los bronquios correspondientes. No se observan derrame pleural ni neumotórax. Aumento de tamaño de los linfonodos supraclaviculares, mediastínicos e hiliares. Además se hacen evidentes linfonodos paracardiacos derechos. Múltiples adenopatías axilares de mayor tamaño que en examen previo, con edema del tejido adiposo circundante. Grandes vasos mediastínicos de trayecto y calibre normales. Corazón de tamaño normal, sin derrame pericárdico. Lesión esclerótica del segundo arco costal izquierdo sin cambios. Catéter de quimioterapia subclavio derecho, con reservorio en pared torácica derecha y extremo distal en vena cava superior.
Impresión: Aumento de tamaño de las adenopatías mediastínicas, hiliares, cervicales y axilares. Nódulo pulmonar del LII no evidente en estudio previo, posiblemente una adenopatia traqueobronquial.